TC DE TÓRAX

HALLAZGOS:
Árbol tráqueo-bronquial principal permeable. Grandes vasos mediastínicos de trayecto y calibre normal. Defecto de llenado en rama lobar inferior derecha compatible con TEP agudo, sin signos de hipertensión pulmonar. Atelectasias segmentarias bibasales y subsegmentaria del lóbulo superior derecho. Resto del parénquima sin sombras de condensación ni nódulos. Leve derrame pleural derecho.. No se observa linfonodos mediastínicos aumentados de tamaño. Corazón de tamaño normal. Importante ascenso de cuerpo , fondo gástrico y unión cardioesofágica a tórax.

IMPRESIÓN DIAGNÓSTICA:
Signos de TEP agudo con compromiso lobar inferior derecho, sin signos de hipertensión pulmonar . Atelectasias segmentarias y subsegmentarias multiples bilaterales. Derrame pleural derecho. Gran hernia diafragmática por deslizamiento.